HALLAZGOS:
Árbol tráqueo-bronquial principal permeable. Tubo de drenaje ingresando por 5º espacio intercostal y con extremo distal a la altura del hilio pulmonar izquierdo. Grandes vasos mediastínicos de trayecto y calibre normal. No se observa desplazamiento de estructuras mediastínicas. Leve a moderado neumotórax izquierdo asociado a condensación atelectásica del lóbulo inferior izquierdo y segmento inferior de la língula. Pequeñas bulas apicales bilaterales de hasta 10 mm. Bandas atelectásicas subsegmentarias basales derechas. Discreto derrame pleural izquierdo No se observa linfonodos mediastínicos aumentados de tamaño. Corazón de tamaño normal.

IMPRESIÓN:
Neumotórax izquierdo leve a moderado en tratamiento. Pequeñas bulas apicales bilaterales. Condensación atelectásica basal izquierda y lingular inferior izquierda. Atelectasias subsegmentarias basales derechas.